TC DE TÓRAX
HALLAZGOS: Traqueostomía bien situada. Secreciones en bronquio fuente derecho y ramas lobares que se extienden a las ramas segmentarias del lóbulo inferior derecho, ocupando gran parte del lumen bronquial. Atelectasia del lóbulo inferior derecho y atelectasia subsegmentarias del lóbulo inferior izquierdo. Disminución en la extensión de gran parte de las condensaciones bilaterales, descritas en el estudio previo. Han aparecido pequeñas condensaciones pulmonares periféricas en língula y lóbulo inferior izquierdo. Resto del parénquima pulmonar sin otros cambios significativos. Derrame pleural bilateral, con leve disminución a derecha y resolución casi total del derrame a izquierda, sin derrame pericárdico. Corazón de tamaño normal. Linfonodos mediastínicos, grandes vasos del mediastino, várices periesofágicas y perigástricas y ateromatosis aortocoronaria, sin cambios. Catéter venoso central con extremo distal en vena cava superior. Sonda enteral con extremo distal infradiafragmático. Clips metálicos en cuerpo gástrico. Resto del estudio sin cambios significativos.
IMPRESIÓN DIAGNÓSTICA: Atelectasia completa del lóbulo inferior derecho, con signos de obstrucción bronquial por secreciones. Considerar aspiración. Leve derrame pleural ipsilateral. Ha disminuido la extensión de gran parte de las opacidades parenquimatosas, descritas previamente. Pequeñas opacidades periféricas língula y lóbulo inferior izquierdo. Resolución de gran parte del derrame pleural izquierdo. Resto del estudio sin cambios significativos.